Descripción de hallazgos:
Árbol traqueo bronquial principal permeable. Bronquiectasias varicosas en el lóbulo medio, principalmente en el segmento medial y en el segmento superior del lóbulo inferior derecho, de menor magnitud. , asociado a algunas impactaciones mucosas, y atelectasia cicatricial parcial del segmento medial del lóbulo medio. No se observan focos de condensación, ni nódulos sospechosos mayores de 4 mm. Superficies pleurales y pericardio sin alteraciones. Corazón de tamaño normal. Grandes vasos mediastínicos de calibre y trayecto habituales. No se identifican linfonodos mediastínicos aumentados de tamaño. Esqueleto torácico sin lesiones infiltrativas.

Impresión diagnóstica:
Bronquiectasias del lóbulo medio e inferior derechos, con fenómenos de impactación mucosa.